Informe de TC de tórax

Hallazgos:
Artefacto de movimiento que limita la interpretación de las imágenes. Aorta torácica de calibre y trayecto conservado en sus segmentos torácicos. No se observan arterias bronquiales prominentes. Tronco de la arteria pulmonar aumentada de calibre, mide 30 mm de diámetro. No se observan defectos de llene en el árbol arterial pulmonar compatibles con trombos. Corazón de tamaño normal. Adenopatías hiliares bilaterales sin cambios significativos respecto a estudio previo. Árbol traqueo-bronquial principal permeable. Ascenso del hemidiafragma derecho. Con respecto a examen previo se observa aumento significativo de las opacidades en vidrio esmerilado de distribución predominantemente central y peribroncovascular, algunas con tendencia a confluir formando focos de relleno alveolar. Persistencia del engrosamiento septal con áreas de retículo intralobulillar, asociado a bronquiectasias y bronquiolectasias por tracción de distribución peribroncovascular predominantemente en lóbulo medio y língula, sin imágenes de panalización ni un gradiente definido, sin cambios. Enfisema paraseptal y centrolobulillar, sin cambios. No se observan focos de condensación. Cambios postquirúrgicos del lóbulo superior derecho y lóbulo medio. No se observa derrame pleural. Resto del examen sin cambios.

Impresión:
Aumento de opacidades en vidrio esmerilado peribroncovascular central con algunos focos de relleno alveolar, que en el contexto debe corresponder a hemorragia alveolar. Eventualmente podría mencionarse un compromiso inflamatorio en el diagnóstico diferencial. Enfermedad intersticial difusa con fibrosis, con patrón inconsistente con UIP. Dilatación del tronco de la arteria pulmonar. Resto sin cambios significativos.